INFORME DE TC DE TÓRAX

HALLAZGOS:
Extensa lesion aortica con componente de hematoma intramural que se extiende desde el origen de la arteria subclavia izquierda hasta la union toracoabdominal y diseccion clásica a distal hasta ambas iliacas. No se identifica compromiso de aorta ascendente, la cual mide 40 mm de diámetro mayor, sin cambios respecto a estudio previo. Existe discreto aumento de calibre del hematoma mural de la aorta en su segmento descendente respecto a estudio previo, mide 17 mm de espesor a nivel de la auricula izquierda, (examen previo 6 mm). Existe dos focos de contraste intramural, uno a 10 mm hacia craneal desde la carina, un segundo punto a 64 mm hacia caudal desde la carina. Destaca que el hematoma mural por sobre la carina se observa espontáneamente denso en fase sin contraste, y compromete a la subclavia izquierda proximal. Como variante anatómica se identifica origen de la arteria carótida común izquierda a partir del tronco braquio cefálico derecho. Resto de grandes vasos mediastínicos de trayecto y calibre normales. Corazón de tamaño normal. Derrame pleural bilateral laminar. Pericardio sin alteraciones. Árbol traqueo bronquial principal permeable. No se observan imágenes de condensación. Atelectasias subsegmentarias bibasales. Se identifica nódulo pulmonar sólido de base pleural de 4 mm a nivel del segmento lateral del LM, identificándose otros dos nódulos sólidos en el segmento basal lateral del LII y en segmento superior de la lingula, de 4 y 5 mm respectivamente. No se identifica linfonodos mediastínicos aumentados de tamaño. Adenopatía axilar izquierda de 14 mm de diámetro menor, sin características sospechosas. No se identifica lesiones óseas de aspecto agresivo.

IMPRESIÓN:
Control de síndrome aortico agudo mixto con componente de hematoma mural en segmento descendente proximal, con signos de resangrado, compromiso del origen de la arteria subclavia izquierda. Nódulos pulmonares de naturaleza indeterminada. Leve derrame pleural bilateral mayor a izquierda.